HALLAZGOS:
Examen técnicamente adecuado, con buena opacificación de la arteria pulmonar y sus ramas. No se observan defectos de llenado en el árbol arterial pulmonar compatibles con trombos. Tronco de la arteria pulmonar de calibre normal, mide 24 mm de diámetro a nivel de la bifurcación. Cámaras cardiacas de tamaño conservado, con relación VD/VI menor a 1. Calcificaciones de vasos coronarios. Grandes vasos mediastínicos de calibre trayecto normales. Ateromatosis parcialmente calcificada aórtica y los vasos supraaórticos. No se observa derrame pleural ni pericárdico. Árbol traqueo-bronquial principal permeable. No se identifican imágenes de condensación ni nódulos sospechosos. Granuloma calcificado 5 mm en la língula. No se observan linfonodos mediastínicos ni hiliares aumentados de tamaño. Esqueleto torácico sin lesiones de aspecto agresivo. Espondilosis dorsal. Alambres de esternotomía alineados y continuos. Vesícula biliar moderadamente distendida, con cálculos en su interior.

IMPRESIÓN DIAGNÓSTICA:
Examen sin evidencias de tromboembolismo pulmonar. Ateromatosis aortocoronaria y de vasos supraaórticos. Espondilosis dorsal. Colecistolitiasis.